Tomografía computada de tórax
Hallazgos: Árbol traqueo-bronquial principal permeable. No se observan focos de condensación. Se observan algunos nódulos de 4 mm en LSD (Imagen 100, 139) y subpleural en LII (Imagen 233), presentes en estudio previo y sin cambios. No se han agregado nuevos nódulos. En lóbulo medio y língula se observan tenues focos de atenuación en vidrio esmerilado, engrosamiento el intersticio y algunas atelectasias subsegmentarias. Tenue retículo periférico en zonas dependientes basales, que estaba presente previamente. No se observa derrame pleural. Corazón de tamaño normal. Pericardio sin alteraciones. Grandes vasos mediastínicos permeables. Ateromatosis aortocoronaria. No se observan linfonodos mediastínicos aumentados de tamaño. Esqueleto torácico sin evidencia de lesiones traumáticas ni destructivas. Cambios degenerativos multisegmentarios.
Impresión: Pequeños nódulos pulmonares inespecíficos sin cambios. Ateromatosis aorto-coronaria.